Antecedentes clínicos de adenocarcinoma de pulmón en tratamiento. Se dispone de tomografía computada del 28 de junio del 2018 para comparar. Hallazgos. Vía aérea principal permeable. Diminución de volumen del proceso expansivo en lóbulo superior izquierdo, tiene un espesor de 10 mm en el plano axial, siendo previamente de 14 mm. Tenue vidrio esmerilado y pérdida de volumen pulmonar adyacente, sin cambios. No se han agregado lesiones nodulares pulmonares ni áreas de condensación. No se observa derrame pleural ni nódulos pleurales. Corazón de tamaño y configuración normales. Arteria pulmonar de calibre normal. Aorta de calibre y trayecto normales. Diminución de tamaño de adenopatías paraaórticas, miden 7 mm en la actualidad siendo previamente de 10 mm. Se ha resuelto las adenopatías cervicales inferiores izquierdas e hiliares izquierdas. Disminución de altura de la plataforma superior de T12.
IMPRESIÓN: Disminución de tamaño del proceso expansivo en el lóbulo superior izquierdo y de las adenopatías mediastínicas, cervicales inferiores e hiliares izquierdas. Resto del examen sin variación.